TC de tórax
Hallazgos: Se logra adecuado contraste a nivel de arteria pulmonar y ramas segmentarias. No se observan defectos de llene sugerentes de trombos. Tronco arteria pulmonar de calibre normal, mide 25 mm a nivel de la bifurcación. Cámaras cardiacas de tamaño normal, sin desviación de septo y con relación VD/VI menor a 1. Grandes vasos mediastínicos de trayecto y calibre normales. Árbol tráqueo-bronquial principal permeable. Opacidades en vidrio esmerilado bilaterales de predominio periférico y basal, con leve engrosamiento septal interlobulillar bibasal. Superficies pleurales y pericardio sin alteraciones. No se observa derrame pleural. No se observa linfonodos mediastínicos aumentados de tamaño.
Impresión: Examen sin evidencias de tromboembolismo pulmonar. Hallazgos altamente sugerentes de neumonía por COVID 19.